TC de tórax
Descripción de hallazgos: Árbol traqueo bronquial principal permeable. No se observan imágenes de condensación ni nódulos. Leve engrosamiento septal en el lóbulo medio. Persisten algunos quistes pulmonares, de hasta 10 mm, sin cambios. Moderado derrame pleural bilateral, asociado a atelectasia completa del LII y atelectasia casi total del LID. Corazón de tamaño normal. Se aprecia moderado derrame pericardico, el cual presenta una densidad aumentada, sugerente de contenido hematico. Extensas calcificaciones de las arterias coronarias. Grandes vasos mediastínicos de trayecto y calibre normal. Prótesis endovascular en vena cava superior. El tronco venoso braquicefalico izquierdo se ve representado por un trayecto cordonal calcificado, que se extiende en forma parcial hacia la vena subclavia izquierda, sugerente de trombosis crónica no recanalizada. La vena acigos persiste de calibre aumentado, asociado a extensa circulación colateral a nivel del mediastino y pared toracica, la cual drena hacia le sistema acigos vía venas intercostales, sin cambios significativos respecto al estudio previo. En el presente control destaca leve mayor densidad del tejido adiposo subcutáneo de la pared toracica y de la grasa mediastInica, posiblemente edema. No se observan linfonodos mediastínicos aumentados de tamaño. Esqueleto torácico sin lesiones destructivas evidentes.
Impresión: Moderado derrame pericardico, con características de hemopericardio. Se sugiere complementar con TC de torax con contraste, para evaluar sangrado activo. Moderado derrame pleural bilateral, asociado a atelectasia de ambos lóbulos inferiores. Pequeños quiste pulmonares, indeterminados, sin cambios. Calcificaciones de las arterias coronarias. Trombosis crónica del tronco venoso braquiocefálico izquierdo y de la vena subclavia izquierda. Circulación colateral en pared torácica y mediastino, sin cambios significativos respecto al estudio previo.